TC de tórax

Hallazgos:
Árbol traqueo-bronquial principal permeable. Pequeños divertículos traqueales superiores de hasta 7 mm. Impactaciones mucosas aisladas en LM y língula. Pulmones sin imágenes de condensación. En el segmento anterior del LSI se identifica un nódulo en vidrio esmerilado de 6 mm (imagen 36, serie 3) y otro nódulo sólido de 5 mm (imagen 53, serie 3). No se observa otros nódulos mayores de 5 mm. Algunos nódulos intracisurales a derecha y subpleurales bilaterales, compatibles con linfonodos. Superficies pleurales y pericardio sin alteraciones. Corazón de tamaño normal. Grandes vasos mediastínicos de trayecto y calibre normales. No se observa linfonodos mediastínicos aumentados de tamaño. Esqueleto torácico sin lesiones traumáticas ni destructivas. Mínima espondilosis dorsal superior.

Impresión:
Nódulos en vidrio esmerilado y sólido en el LSI, de naturaleza indeterminada, que se sugiere controlar en 6 - 12 meses.